TC de tórax

Hallazgos:
Vía aérea principal permeable. No se observa focos de condensación. Nódulo sólido del segmento anterior del lóbulo superior izquierdo, de bordes bien definidos, con centro hipodenso, que permanece sin variaciones significativas de tamaño, mide 12.7 mm, vol 0.86 mL (previo misma técnica 12.9 mm, vol 0.86 mL). Grandes vasos mediastínicos permeables y de calibre normal. Placas ateromatosas hipodensas parietales aórticas. Corazón de tamaño normal. Calcificaciones en arterias coronarias, no se observa derrame pericárdico. Tampoco se observa derrame pleural ni adenopatías. Sin lesiones óseas de carácter agresivo.

Impresión diagnóstica:
Nódulo sólido pulmonar izquierdo, sin cambios. Ateromatosis aortocoronaria.